TOMOGRAFÍA COMPUTADA DE TÓRAX
ANTECEDENTES: Control de cáncer de colon. Se cuenta con estudios previos, el último del 27/05/20.
DESCRIPCIÓN DE HALLAZGOS: Árbol traqueo-bronquial principal permeable. Se mantienen las imágenes de impactación mucosa de bronquios segmentarios en el lóbulo medio, la língula y el lóbulo inferior izquierdo. Persisten los pequeños nódulos en vidrio esmerilado periféricos, sin variación significativa. No se observa focos de condensación ni nódulos sólidos pulmonares. Superficies pleurales y pericardio sin alteraciones. Corazón de tamaño normal. Grandes vasos mediastínicos de trayecto y calibre conservado. Ateromatosis cálcica del arco aórtico, vasos supraaórticos y aorta descendente. No se identifican linfonodos mediastínicos mayores a 10 mm. Reservorio de quimioterapia en el tejido subcutáneo de la región pectoral derecha, con extremo distal del catéter en vena cava superior, sin cambios. No se observan lesiones óseas de aspecto agresivo, posibles secuelas traumáticas costales anteriores izquierdas.
IMPRESIÓN DIAGNÓSTICA: Examen sin signos de diseminación torácica. Ateromatosis aórtica y de vasos supraaórticos.